Tomografía computada de tórax
Hallazgos: Tráquea y bronquios principales permeables y de calibre normal. Pequeño granuloma calcificado en el lóbulo inferior izquierdo. Opacidad triangular en el lóbulo inferior izquierdo, de aspecto residual. Superficies pleurales normales. Grandes vasos de configuración y calibre conservado. No se observan linfonodos hiliares o mediastínicos aumentados de tamaño. Glándulas suprarrenales normales.
Impresión: Examen sin hallazgos sugerentes de diseminación secundaria intratorácica.